TC de tórax
Hallazgos: Adecuada opacificación de la arteria pulmonar y de sus ramas principales, no observando defectos de llene del árbol arterial pulmonar compatibles con trombos. Tronco de la arteria pulmonar mide 26 mm. Cámaras cardíacas de tamaño conservado, con relación VD/VI menor a 1. Aorta de calibre conservado. Placas de ateroma mixtas de la aorta descendente, algunas de ellas de superficie irregular. Vía aérea principal permeable. Engrosamiento e imágenes de ocupación en algunos bronquios subsegmentarios de los segmentos basales posteriores de ambos lóbulos inferiores y anteromedial del lóbulo inferior izquierdo Ha aparecido un foco en vidrio esmerilado de distribución peribroncovascular en el segmento anterior de lóbulo superior derecho asociado a algunas opacidades nodulares centrolobulillares mal definidas y pequeños focos en lóbulo medio. Resolución significativa, aunque parcial, de los focos en vidrio esmerilado del lóbulo superior izquierdo, persistiendo en su lugar algunas opacidades nodulares centrolobulillares de similar atenuación. Los nódulos centrolobulillares de los lóbulos inferiores, en este control han aumentado en número y se han agregado áreas de consolidación hacia ambas bases, mayores en el lóbulo inferior izquierdo, asociada a engrosamiento y ocupación bronquial. Estos últimos pueden corresponder a condensación más que a atelectasias. La masa pulmonar derecha no muestra cambios significativos. Resto del estudio sin cambios significativos que consignar.
Impresión diagnóstica: Estudio sin evidencias de tromboembolismo pulmonar. Ha aparecido un foco en vidrio esmerilado en lóbulo superior derecho y otros más pequeños en lóbulo medio. Han aumentado las opacidades centrolobulillares y focos de consolidación en ambos lóbulos inferiores, particularmente en base izquierda. Regresión parcial de los focos en vidrio esmerilado del lóbulo superior izquierdo.